TC de tórax

Descripción de hallazgos:
Árbol tráqueo-bronquial principal permeable. Grandes vasos mediastínicos de trayecto y calibre normal. Múltiples nódulos pulmonares de distintos tamaños, distribuidos al azar, los mayores de 13 mm en segmento basal lateral de LII, de 12 mm en segmento basal posterior de LII y de 12 mm en segmento basal posterior de LID. Atelectasias subsegmentarias en LSD y en ambas bases. No se observa derrame pleural. No se observa linfonodos mediastínicos aumentados de tamaño. Corazón de tamaño normal.

Impresión:
Nódulos pulmonares compatibles con metastasis. Atelectasias subsegmentarias bilaterales.